Informe de TC de tórax
Hallazgos: Artefacto por movimiento respiratorio. Árbol traqueo-bronquial principal permeable. Leve engrosamiento de las paredes bronquiales. No se observa imágenes de condensación. Persiste nódulo de 3 mm en el segmento basal lateral del lóbulo inferior izquierdo, sin cambios. No han aparecido nuevos nódulos. Corazón de tamaño normal. Superficies pleurales y pericardio sin alteraciones. Grandes vasos mediastínicos de calibre y trayecto normales, permeables. Ateromatosis cálcica aórtica. No se observa adenopatías mediastínicas, hiliares ni axilares. Nódulo tiroídeo derecho hipodenso de 6 mm, sin cambios. Esqueleto torácico sin lesiones destructivas. Pequeña hernia hiatal por deslizamiento. Se ha hecho evidente un nódulo sólido de contornos poco definidos en la región medial de la mama izquierda, de 16 mm.
Impresión diagnóstica: Nódulo sólido mamario izquierdo, que puede ser de origen neoplásico. Pequeño nódulo en lóbulo inferior izquierdo, sin cambios respecto a examen previo. Nódulo tiroídeo derecho. Ateromatosis cálcica aórtica.